Tomografía computada de tórax
Descripción de hallazgos: Árbol tráqueo-bronquial principal permeable. Pulmones bien insuflados, sin imágenes de condensación ni nódulos sospechosos. No se observa derrame pleural. Grandes vasos mediastínicos de trayecto y calibre normal. No se observa linfonodos mediastínicos aumentados de tamaño. Linfonodos axilares levemente prominentes. Corazón de tamaño normal. No se observan lesiones óseas.
Impresión: Examen sin hallazgos significativos.